INFORME DE TC DE TÓRAX
DESCRIPCIÓN DE HALLAZGOS: Arbol traqueo-bronquial principal permeable. No se observa foco de condensación.Nódulo calcificado de 4.5 mm ubicado en segmento superior del LII Fenómenos atelectásicos en lóbulos inferiores. Se identifican placas pleurales, bilaterales tanto en lóbulos superiores como inferiores con afectación de pleura diafragmática, algunas presentan calcificaciones. Corazón de tamaño normal. Aorta ascendente mide 31 mm, la aorta descendente 27 mm y el tronco de la arteria pulmonar 26 mm. Ateromatosis aórtica. Linfonodo subcarinal de 9 mm, se observan linfonodo calcificado hiliar izquierdo. Lóbulo tiroideo izquierdo con imagen hipodensa de 3 mm No se demostró masas ni tejido remanente en el área de ubicación del timo. Esqueleto óseo sin alteraciones. Esófago con sonda enteral avanzada hasta el piloro
IMPRESIÓN: Placas pleurales parcialmente calcificadas, concordantes con enfermedad pleural por exposición al asbesto Nodulo tiroideo izquierdo.